Informe de TC de tórax

Hallazgos:
Vía aérea permeable. Corazón de configuración normal. No se observa derrame pericárdico. No se identifican adenopatías hiliares ni mediastínicas, tampoco maxilares ni supraclaviculares. No se observan focos de condensación ni nódulos sospechosos. No hay derrame pleural ni neumotórax. Opacidad de decúbito en bases pulmonares. Con algoritmo óseo no se demuestran lesiones horas extremo gástricas.

Impresión:
Examen sin evidencias de la lesión contusa en el tórax.